Hallazgos: Examen limitado por adquisición en espiración y artefacto de movimiento respiratorio. Vía aérea central permeable. Moderado derrame pleural bilateral, mayor a derecha, sin signos de loculación, con densidad de agua. Atelectasias de ambos lóbulos inferiores. Leve derrame pericárdico, hacia inferior con contenido hiperdenso de aspecto hemático residual. Corazón de tamaño conservado. Cambios quirúrgicos de reemplazo de válvula aórtica y de raíz aórtica. Mínima cantidad líquido periaórtico impresiona contexto postquirúrgico. Calcificaciones en arterias coronarias. No se observa neumomediastino. Grandes vasos mediastínicos de calibre normal. Placas de ateroma cálcicas en aorta descendente. Electrodos epicárdicos. Clips quirúrgicos prevasculares. Esternotomía con alambres continuos, leve cantidad de líquido en el mediastino retroesternal, que impresiona en contexto postquirúrgico. No se observa adenopatías mediastínicas. En relación al tercio medio del esófago torácico se identifica una saliente de perfil sacular, con dirección lateral izquierda y cefálica que mide aproximadamente 40 x 6 mm en los ejes cefalocaudal y anteroposterior. No se observa lesiones óseas destructivas. Cambios degenerativos multisegmentarios de la columna dorsal. Imagen nodular exofítica renal izquierda de 36 mm, posiblemente quística. Divertículos de colon en segmentos evaluables, no complicados.
Impresión: Moderado derrame pleural bilateral. Cambios quirúrgicos mediastínicos, con leve contenido hemático. Ateromatosis aortocoronaria. Divertículo esofágico.